TC de tórax
Hallazgos: Tráquea y bronquios principales permeables, de calibre normal. No se observan focos de condensación. Nódulo pulmonar de 4 mm en el segmento anterior del lóbulo superior derecho, sin cambios. También persisten pequeñas opacidades nodulares periféricas en el lóbulo inferior izquierdo, sin variaciones. No se observa derrame pleural ni neumotórax. Ateromatosis cálcica aórtica, con leve dilatación de su porción ascendente hasta 40 mm, sin cambios. Resto de grandes vasos mediastínicos de calibre normal, con trayecto aberrante de la arteria subclavia derecha como variante anatómica. Corazón de tamaño normal, con cambios postquirúrgicos de revascularización miocárdica. Calcificaciones coronarias. No se observa derrame pericárdico. Linfonodos mediastínicos de tamaño normal. Suturas metálicas esternales indemnes. Electrodos epicárdicos.
Impresión: Nódulos pulmonares bilaterales, sin cambios. Ateromatosis cálcica aórtica y de arterias coronarias, con signos de revascularización miocárdica.